TC de tórax
Descripción de hallazgos: Traqueostomía bien posicionada. Secreciones en el lumen de la tráquea y bronquios segmentarios del lóbulo inferior derecho. Vía aérea permeable. Persisten focos de condensación y atelectasia que comprometen casi la totalidad de los lóbulos inferiores y parte del lóbulo medio, con mayor compromiso del lóbulo inferior derecho. Derrame pleural bilateral moderado, de leve mayor cuantía que en examen previo. A izquierda el derrame presenta signos de loculación. Leve neumotórax derecho. El neumotórax izquierdo se ha resuelto. Grandes vasos mediastínicos de calibre conservado, permeables. Corazón de tamaño normal. Derrame pericárdico severo, también mayor que en examen previo. Linfonodos mediastínicos e hiliares sin cambios. Sondas enterales con extremos distales avanzados a abdomen. Dos tubos de drenaje pleural derecha, uno con extremo en la región basal anterior y otro con extremo en la región posteroapical. Un tubo de drenaje basal anterior en el espacio pleural izquierdo. Catéter yugular derecho con extremo distal en vena cava superior y catéter central izquierdo con extremo distal en vena innominada. Barra y tornillos de osteosíntesis en columna dorsal.
Impresión: Aumento del derrame pleural bilateral, a izquierda loculado. Severo derrame pericárdico. Condensación y atelectasia los lóbulos inferiores. Leve neumotórax derecho. Resolución del neumotórax izquierdo.